TOMOGRAFÍA COMPUTADA DE TÓRAX

HALLAZGOS:
Árbol tráqueo-bronquial principal permeable. Grandes vasos mediastínicos de trayecto y calibre normal. Foco de condensación pulmonar nodular de base pleural en el segmento basal anterior del lóbulo inferior derecho, de 20 mm de diámetro, de contornos irregulares y con un área central de menor realce tras la administración del medio de contraste. En la vecindad se observa micronódulos agrupados de ubicación subpleural y septal, lo que sugiere distribución perilinfática. El bronquio subsegmentario que llega a esa lesión presenta además engrosamiento nodular del intersticio peribroncovascular. Linfonodos hiliares derechos aumentados de tamaño (el mayor de 2,2 cm). Linfonodos mediastínicos paratraqueales derechos discretamente aumentados de tamaño (el mayor de aproximadamente 14 mm), algunos calcificados parcialmente. Linfonodo mediastínico prevascular aumentado de tamaño (12 mm). No hay evidencia de derrame pleural ni neumotórax. Corazón de tamaño normal sin signos de derrame pericárdico.

IMPRESIÓN DIAGNÓSTICA:
Foco de condensación periférico con necrosis central asociado a micronódulos de distribución perilinfática y adenopatías hiliares y mediastínicas. Considerar la posibilidad de un proceso pulmonar granulomatoso, infeccioso o de otra naturaleza . Parece menos probable una lesión neoplásica.